TC de tórax

Hallazgos:
Tráquea y bronquios principales permeables, de calibre conservado. Parénquima pulmonar de estructura normal, sin focos de condensación ni nódulos pulmonares mayores a 3 mm. No se identifica derrame pleural. Grandes vasos de trayecto conservado. La aorta ascendente mide 27 mm y la descendente mide 22 mm. Se observan algunas calcificaciones parietales en el arco aórtico. El tronco de la arteria pulmonar mide 26 mm. Corazón de tamaño normal. Pericardio sin alteraciones. Linfonodos mediastínicos, hiliares y parietales sin alteraciones.

Impresión:
Examen sin evidencias de diseminación intra torácica de su enfermedad de base. Ateromatosis cálcica aórtica.